TC de tórax

Hallazgos:
Aorta torácica La válvula presenta morfología tricúspide, con leve calcificación y engrosamiento de sus velos. Mínima calcificación que se extiende hacia el tracto de salida del VI en 1 mm. Medidas (mm): Anillo -diámetros: 23.4 X 21.4 mm - Área: 409 mm2 - Perímetro: 73 mm Senos de Valsalva 32 mm Unión sino-tubular 24 mm Aorta ascendente 33 mm Aorta descendente 22 mm Distancia tronco izquierdo -anillo : 12 mm Distancia c. derecha - anillo : 12 mm Ángulo mejor proyección de trabajo: Oblicua anterior derecha 4°, craneal 9° Aorta abdominal Presenta un diámetro máximo de 20 mm, y un diámetro mínimo de 14 mm calcificacion: moderada Principales vasos viscerales permeables. Estenosis moderada del origen de la arteria renal izquierda. Arteria mesentérica superior permeable. Arterias ilíacas diámetro mínimo (mm.) Derecha Iliaca común : 6.8 Iliaca externa : 5.4 Femoral común : 5.8 Izquierda Iliaca común : 8.8 Iliaca externa : 4,3 Femoral común : 6.8 Arterias ilíacas calcificación: Derecha Iliaca común : severa Iliaca externa : leve Femoral común : moderada Izquierda Iliaca común : leve Iliaca externa : leve Femoral común : leve Arterias ilíacas tortuosidad: Derecha Iliaca común : leve Iliaca externa : leve Femoral común : leve Izquierda Iliaca común : leve Iliaca externa : leve Femoral común : leve Incidentalmente se aprecia estenosis significativa en el segmento visible de arteria femoral superficial bilateral. Otros hallazgos: Moderada calcificación del anillo valvular mitral en su aspecto lateral e inferior. Arterias coronarias con ateromatosis cálcica lesiones de aspecto significativa en DA media y ACx proximal. Diverticulosis de colon. Hiperplasia de glándulas suprarrenales. Tráquea y bronquios principales permeables. Atelectasia subsegmentaria basal izquierda. Ateromatosis de segmento proximal de la arteria subclavia izquierda. Arterias subclavias, ateromatosis leve.

Impresión:
Estenosis de arteria renal izquierda Enfermedad ateromatosa coronaria y aorto - femoral. Acceso vascular ilio femoral de pequeño calibre, el diámetro mínimo a derecha de 5.4 mm y a izquierda 4.3 mm Enfermedad arterial oclusiva de extremidades inferiores.